TC DE TÓRAX

DESCRIPCIÓN DE HALLAZGOS:
Arbol tráqueo bronquial principal permeable. Nódulo pulmonar sólido de bordes espiculados de 23 cm. de diámetro mayor localizado a nivel del segmento anterior izquierdo Dos nódulos subpleurales sólidos con calcificaciones en su interior, con tendencia a la confluencia de 1 cm. de diámetro mayor localizados en segmento lingular. Nódulos confluentes sólidos con calcificación interna localizados a nivel del segmento superior derecho. Nódulo sólido de bordes irregulares de 19 mm. localizado en segmento medial del lóbulo medio. Nódulo sólido de 3 mm. localizado en segmento basal lateral del lóbulo medio. Nódulo de 28 mm en el segmento basal medial del LID, con calcificaciones en su interior Imágenes de enfisema centro-lobulillar en ambas bases pulmonares. Grandes vasos mediastínicos de calibre y trayecto conservado. No se observan linfonodos aumentados de tamaño hiliares ni mediastínicos. Corazón de tamaño normal. Superficies pleurales y pericárdica sin alteraciones. No se observa derrame pleural. Esqueleto torácico sin lesiones. Nódulo tiroideo de 7 mm a derecha.

IMPRESIÓN:
Nódulos sólidos pulmonares bilaterales sin atributos de especificidad que no evolucionan al correlacionar con exámenes previos. Entre los diagnósticos diferenciales de lesiones nodulares con calcificaciones cabe mencionar secuelares fibróticas, amiloidosis y presentación poco habitual de una enfermedad granulomatosa.